Tomografía computada de tórax
Descripción de hallazgos: Persiste el derrame pleural bilateral de cuantía importante, estable a derecha y con discreto aumento a izquierda. Condensación prácticamente global del lóbulo inferior derecho. Condensación periferica del lóbulo inferior izquierdo. Han aparecido algunas áreas de atenuación en vidrio esmerilado en el lóbulo superior derecho. A izquierda en cambio han disminuido en relación a TAC previo. El árbol traqueo bronquial principal se observa permeable. Las estructuras vasculares mediastínicas no presentan alteraciones. No se observa imágenes sugerentes de tromboembolía pulmonar. Calcificaciones en arterias coronarias. Línea venosa en vena cava superior. No se observa neumotórax. Sonda enteral avanzada hasta estómago.